INFORME DE TC DE TÓRAX
DESCRIPCIÓN DE HALLAZGOS: Adecuado contraste de la arteria pulmonar y sus ramas. Disminución de calibre con defectos de llene, algunos lineales y la mayoría excéntricos adheridos a la pared vascular, en las ramas de la arteria pulmonar para los segmentos anterior del lóbulo superior derecho, del lóbulo medio, segmentos basales posterior, lateral y anterior del lóbulo inferior derecho, basal anteromedial y basal posterior del lóbulo inferior izquierdo compatibles con trombos. El tronco arteria pulmonar levemente dilatado, mide 30 mm. Cámaras cardíacas de tamaño normal. No se observa derrame pericárdico ni trombos intracavitarios. Aorta torácica de calibre normal. No se observa adenopatías ni derrame pleural. Vía aérea principal permeable. No se identifica focos de condensación ni nódulos pulmonares sospechosos. Esqueleto torácico sin lesiones destructivas.
IMPRESIÓN DIAGNÓSTICA: Hallazgos compatibles con tromboembolismo pulmonar bilateral crónico, según lo descrito. Leve dilatación de la arteria pulmonar.